Tomografía computada de tórax
Hallazgos: Arbol traqueo-bronquial principal permeable, con presencia de traqueoceles laterales derechos Se observan al menos 9 nódulos pulmonares: Nódulo sólido de 6 mm en relación al segmento lateral del LID, no visualizado en examen previo, debido a la atelectasia asociada al derrame. Nódulo sólido de 6 mm en el segmento medial del lóbulo medio y los otros de hasta de 4 mm en el LSD y lóbulos inferiores, es tos últimos visibles previamente., sin cambios. Engrosamiento septal subpleural bibasal, de marcado predominio en LID, asociado a algunas bronquiolectasias y bandas densas bibasales. Imagen quística de 10 mm en relación al segmento lateral del lóbulo medio. Corazón de tamaño conservado. Grandes vasos mediastínicos de trayecto y calibre conservados. El tronco de la arteria pulmonar mide 36 mm, la aorta ascendente mide 32 mm. No se observa evidente trombosis yugular en este control. No se observan linfonodos mayores a 10 mm. En el espesor del músculo subescapular derecho, hacia su aspecto superior, se identifica lesión con densidad grasa de 54 mm de longuitud cefalocaudal, compatible con lipoma. No se identifican lesiones óseas destructivas
Impresión diagnóstica: Nódulos pulmonares de naturaleza indeterminada. Cambios fibróticos en lóbulo inferior derecho. Lipoma del músculo subescapular derecho.